Informe de TC de tórax

Hallazgos:
Árbol traqueobronquial principal permeable. Grandes vasos mediastínicos de trayecto y calibre normal. Enfisema centrolobulillar y paraseptal bilateral, de predominio en lóbulos superiores. Se observan dos nódulos adyacentes a la cisura menor de 8 y 9 mm, los que impresionan corresponder a linfonodos. Extenso foco condensación que compromete fundamentalmente el segmento superior del lóbulo inferior derecho y que se extiende a los segmentos posterior del lóbulo superior y basales lateral y posterior del lóbulo inferior. Dicho foco presenta algunos bordes bien definidos y lobulados, con escaso broncograma aéreo y algunas imágenes aéreas en su interior que corresponden enfisema. Derrame pleural derecho leve. Adenopatía hiliar derecha de 19 mm que contacta el bronquio para el segmento lateral del lóbulo medio, sin obstruirlo. Linfonodos mediastínicos subcarinales , paratraqueales bilaterales y prevasculares superiores, de hasta 12 mm. También se observa linfonodos yugulares inferiores bilaterales de similar tamaño. Corazón de tamaño normal. Ateromatosis mixta de aorta y ramas principales. Numerosas imágenes hipodensas hepáticas de hasta 10 mm.

Impresión:
Condensación de los segmentos posteriores derechos. Se sugiere estudio histológico por la posibilidad de lesión neoplásica. Nódulos pulmonares derechos paracisurales, posiblemente linfonodos intrapulmonares. Enfisema pulmonar. Adenopatías hiliares y mediastínicas. Ateromatosis aortica. Lesiones hipodensas hepáticas.